Hallazgos:
Árbol traqueo-bronquial principal permeable. Compromiso parenquimatoso bilateral difuso, de predominio periférico y basal, caracterizado por múltiples focos de vidrio esmerilado y condensaciones. No identifico derrame pleural ni pericárdico. Corazón de tamaño normal en límite alto. Grandes vasos mediastínicos de trayecto y calibre normales. No se observan linfonodos mediastínicos aumentados de tamaño. Esqueleto torácico sin lesiones de aspecto agresivo. Hernia hiatal por deslizamiento.

Impresión:
Hallazgos altamente sugerentes de neumonía COVID 19.